TC de tórax

Hallazgos:
Árbol traqueo-bronquial principal permeable. Pulmones hipoinsuflados, sin imágenes de condensación ni nódulos. Superficies pleurales y pericardio sin alteraciones. Corazón de tamaño normal. Grandes vasos mediastínicos de trayecto y calibre normales. Compromiso ateromatoso de arco aórtico y aorta descendente, distal al origen de la arteria subclavia izquierda. No se observan linfonodos mediastínicos aumentados de tamaño. Cambios degenerativos en columna dorsal, sin lesiones traumáticas ni infiltrativas evidentes.

Impresión:
Ateromatosis aórtica.